TOMOGRAFÍA COMPUTADA DE TÓRAX

HALLAZGOS:
Vía aérea principal permeable. No se observan focos de condensación ni nódulos pulmonares sospechosos. Pequeños nódulos pulmonares centrolobulillares periféricos en el segmento posterior del lóbulo superior derecho. No se observa derrame pleural. Fenómenos atelectásicos basales derechos. Grandes vasos mediastínicos de trayecto y calibre conservado. Corazón de tamaño normal. Calcificaciones en arterias coronarias. Linfonodos mediastínicos menores de 10 mm. Algunas várices en relación con el esófago distal. Esqueleto torácico sin lesiones destructivas.

IMPRESIÓN:
Pequeñas densidades nodulares en el lóbulo superior derecho, posiblemente de origen inflamatorio. Ateromatosis de arterias coronarias.